Informe de TC de tórax
Hallazgos: En origen de bronquio del segmento apical del lóbulo superior derecho se observa engrosamiento irregular de su pared, con imagen de atenuación cálcica, de aproximadamente 6 mm en su eje sagital oblíco, que se asocia a atelectasia subsegmentaria apical. El bronquio en cuestión mide 4 mm. Bronquio segmentario basal lateral derecho con engrosamiento parietal y tapones mucosos parciales subsegmentarios. Nódulos centrolobulillares escasos y pequeños en ambos pulmones de predominio basal. No se observan focos de condensación. Leve engrosamiento de pleural basal posterior de lóbulo inferior derecho y banda atelectásica subsegmentaria Corazón de tamaño normal. Pericardio sin alteraciones. Grandes vasos mediastínicos de trayecto y calibre conservados. Ateromatosis de la aorta, coronarias y vasos supraórticos. Como variante anatómica se observa tronco común de arteria braquiocefálica y arteria carótida izquierda. Linfonodos mediastínicos de tamaño normal. Sin lesiones de aspecto infiltrativo en esqueleto torácico.
Impresión: Imagen con densidad cálcica en bronquio subsegmentario proximal del lóbulo superior derecho que puede corresponder a un cuerpo extraño o un bronquiolito. Atelectasia subsegmentaria apical derecha secundaria.